Tomografía computada de tórax
Antecedentes clínicos: Estudio preoperatorio de estenosis mitral.
Hallazgos: Aorta torácica de calibre conservado con diámetro máximo de 35 mm en aorta ascendente donde no se observa calcificación parietal significativa. Leve calcificación en arco y aorta descendente. Troncos vasculares supraaórticos de configuración habitual, con pequeña calcificación en tronco arterioso braquiocefálico. Corazón con signos de crecimiento de cavidades izquierdas y severa calcificación del anillo mitral. Leve calcificación en el plano valvular aórtico. Calcificaciones en vasos coronarios. Pericardio fino, sin derrame ni adherencias fijas a la pared anterior del tórax. La distancia mínima del borde posterior del esternón a la pared del VD es de 10 mm. Vía aérea central principal permeable. No identifico focos de condensación ni nódulos sospechosos. Banda atelectásica basal izquierda. Linfonodos mediastínicos menores de 10 mm. Esqueleto torácico sin lesiones agresivas evidentes. Calcificaciones vasculares en hilio esplénico.
Impresión diagnóstica: Esclerosis cálcica del anillo mitral asociado a crecimiento de cavidades izquierdas. Ateromatosis aórtica, coronaria y de troncos supraaórticos, sin calcificación parietal significativa en aorta ascendente.